TC DE TÓRAX
HALLAZGOS: Algunos de los nódulos pulmonares visibles previamente, han disminuido de tamaño, en lóbulo medio y língula, permaneciendo el resto de ellos de similar dimensión. Por ejemplo, el nódulo del lóbulo medio de 6 mm mide actualmente 3 mm (imagen 208). No han aparecido nuevos nódulos pulmonares. Corazón de tamaño normal. No se observa derrame pericárdico. No se observa derrame pleural ni neumotórax. Grandes vasos mediastínicos de trayecto y calibre normales. Reservorio subcutáneo izquierdo, con su extremo distal en vena cava superior, sin cambios. Linfonodo hiliar derecho de 9 mm, no presenta cambios. El linfonodo retrocrural derecho ha disminuido de 8 a 5 mm. Esqueleto torácico sin evidencias de lesión ósea traumática ni destructiva.
IMPRESIÓN: Control de cáncer de colon etapa IV, con nódulos pulmonares bilaterales la mayoría estables en tamaño y algunos más pequeños. Disminución de tamaño de la adenopatía retrocrural derecha. Resto del examen sin cambios significativos que consignar.